Tomografía computada de tórax
Descripción de hallazgos: Tubo endotraqueal con extremo distal a 35mm de la carina. Tráquea y bronquios principales permeables. Algún grado de engrosamiento de paredes bronquiales. Opacidades parcheadas en vidrio esmerilado bilaterales, de distribución central, mayor en lóbulo superior derecho, lóbulo medio y superior del lóbulo inferior derecho. Algunos nódulos centrolobulillares mal definidos. Leve derrame pericárdico. Superficie pleural sin alteraciones. Grandes vasos mediastínicos de calibre y trayecto normales. Corazón de tamaño normal. No se observan linfonodos aumentados de tamaño. Esqueleto torácico sin lesiones traumáticas ni infiltrativas evidentes. Sonda enteral con extremo distal en estomago.
Impresión diagnóstica: Opacidades en vidrio esmerilado parcheadas bilaterales, mayor a derecha, compatibles compromiso inflamatorio-infeccioso, considerar neumonía aspirativa como diagnostico diferencial. Leve derrame pericárdico.